Descripción de hallazgos:
Árbol traqueo bronquial principal permeable. No se identifican imágenes de condensación ni nódulos pulmonares de aspecto sospechoso. No se observa derrame pleural. Pericardio fino. Corazón de tamaño normal. Grandes vasos mediastínicos de trayecto normal. Tronco de la arteria pulmonar mide 22 mm de diámetro. Ganglios mediastínicos posteriores adyacentes a la aorta ascendente aumentados de tamaño, miden hasta 9 mm en el eje menor. Imagen nodular en lóbulo izquierdo de tiroides de 40 x 30 mm de diámetro. No se observan lesiones óseas traumáticas ni infiltrativas en esqueleto torácico.

Impresión:
Ganglios mediastínicos posteriores paraaórticos aumentados de tamaño. Nódulo tiroideo izquierdo.